Tomografía computada de tórax
Hallazgos: Vía aérea principal permeable, con secreciones en el lumen de la tráquea y bronquio fuente izquierdo. Tubo traqueal a 47 mm de la carina. Atelectasia parcial del lóbulo inferior izquierdo. Fenómenos atelectásicos del segmento apicoposterior de lóbulo superior izquierdo, língula y región posterior del lóbulo inferior derecho. No se observa nódulos pulmonares sospechosos. Leve derrame pleural izquierdo y laminar derecho. Grandes vasos del mediastino permeables y de calibre conservado. Placas de ateroma calcificadas parietales aórticas y en troncos supraaórticos. Corazón de tamaño normal. Linfonodos mediastínicos de tamaño conservado. Aumento de tamaño la glándula tiroides, con nódulos bilaterales. Sonda enteral avanzada a estómago. Esqueleto torácico sin lesiones destructivas. Catéter central derecho con extremo distal en vena cava superior. Aerobilia.
Impresión: Atelectasias bilaterales, mayores en lóbulo inferior izquierdo. Mínimo derrame pleural bilateral. Bocio nodular. Ateromatosis aórtica y de troncos supraaórticos.